DESCRIPCIÓN DE HALLAZGOS:
Árbol traqueo-bronquial principal permeable. Tubo traqueal de posición baja con extremo distal a 7 mm de la carina. Focos de condensación en los segmentos basal superior, basal medial, basal lateral y basal posterior del lóbulo inferior derecho y basal posterior, basal lateral y basal anteromedial del lóbulo inferior izquierdo. Opacidades en vidrio esmerilado con algunas zonas más confluentes, peribroncovasculares en ambos lóbulos superiores y en el lóbulo medio. Superficies pleurales y pericardio sin alteraciones. Corazón de tamaño normal. Grandes vasos mediastínicos de trayecto y calibre normales. No se observan linfonodos mediastínicos aumentados de tamaño. Esqueleto torácico sin lesiones.

IMPRESIÓN:
Extensos focos de condensación bibasales, con opacidades en vidrio esmerilado con algunas áreas más confluentes peribroncovasculares bilaterales sugerentes de proceso infeccioso multifocal en evolución.